Informe de TC de tórax

Descripción de hallazgos:
Examen limitado por adquisición en espiración y por artefacto de movimiento respiratorio. Pulmones escasamente insuflados, presentando atelectasias hipoventilatorio extensas en ambos lóbulos inferiores, más confluentes en la base derecha. Engrosamiento liso de los septos interlobulillares de predominio basal. Aumento de la densidad del parénquima en vidrio esmerilado presuntamente por hipoventilación. Derrame pleural leve a derecha y mínimo a izquierda. Silueta cardíaca de tamaño aumentado globalmente con crecimiento ambas aurículas. Aorta torácica y arteria pulmonar de calibre normal. Linfonodos mediastínicos de menos de 10 mm. Sonda enteral por esófago torácico con extremo distal dirigido hacia abdomen. Vía venosa, insertada en la vena humeral derecha con extremo en aurícula derecha. No observo neumotórax, ni neumomediastino.

Impresión:
Signos de edema pulmonar intersticial. Atelectasias basales. Derrame pleural leve de predominio derecho. Cardiomegalia, crecimiento bi auricular.